Informe de TC de tórax
Hallazgos: El pequeño nódulo del segmento apical del lóbulo superior derecho y el nódulo lingular no presentan cambios al comparar con estudios previos. No han aparecido las imágenes nodulares. Bandas atelectásicas basales bilaterales. Superficies pleurales normales. Grandes vasos de configuración y calibre conservado. No se observan linfonodos hiliares o mediastínicos aumentados de tamaño.
Impresión: Nódulos pulmonares sin variaciones. Bandas atelectásicas basales bilaterales.